Informe de TC de tórax

Descripción de hallazgos:
Persisten los linfonodos hiliares y mediastínicos aumentados de tamaño, sin variaciones al comparar con el estudio anterior. En el parénquima persisten también las densidades centro lobulillares, aumento de densidad en vidrio esmerilado y áreas de atrapamiento aéreo, también sin variaciones. No se han agregado nódulos ni focos de condensación. Corazón y grandes vasos de aspecto normal.

Impresión:
Escasas adenopatías hiliares y mediastínicas, inespecífica, sin variaciones al comparar con estudio anterior. No se observan variaciones en las alteraciones parenquimatosas visibles en estudio anterior y que pueden ser manifestación de una enfermedad pulmonar secundaria al uso de tabaco.